TC de tórax
Hallazgos: Adecuado contraste de la arteria pulmonar y sus ramas principales. No se observan defectos de llene sugerente de trombos. Tronco de la arteria pulmonar de calibre normal, mide 26 mm. Discreto aumento de tamaño de las cámaras cardíacas derechas, con una relación VD / VI mayor de 1. Aorta torácica de calibre normal. No se observan linfonodos mediastínicos aumentados de tamaño. No se observa derrame pleural. Vía aérea principal permeable. No se observan focos de condensación ni nódulos pulmonares sospechosos. Atelectasias bibasales. Esqueleto torácico sin lesiones destructivas.
Impresión: Examen sin evidencias de tromboembolismo pulmonar. Leve dilatación de cámaras cardíacas derechas.